Hallazgos: Árbol traqueobronquial permeable. Pulmones sin imágenes de condensación. Pequeños nódulos sólidos de hasta 3 mm en segmentos anterior del lóbulo superior derecho (imagen 83), en lóbulo medio (imagen 158) y en língula (imagen 161 ). Pequeños nódulos calcificados en lóbulo superior derecho y lóbulo inferior izquierdo, benignos. Trazas de enfisema centrolobulillar. Superficies pleurales y pericardio sin alteraciones. Grandes vasos mediastínicos de calibre normal. Corazón de tamaño conservado. Ateromatosis coronaria. Adenopatías epipericárdicas bilaterales de hasta 10 mm. Adenopatía axilar derecha de 12 mm. En abdomen se observa aumento de atenuación difuso de la raíz del mesenterio y algunas adenopatías en hilio hepático y portocavas de hasta 15 mm. No se observan lesiones óseas destructivas en el esqueleto torácico. Signos de daño hepático crónico.
Impresión: Nódulos pulmonares de hasta 3 mm, indeterminados. Trazas de enfisema centrolobulillar. Adenopatías mediastínicas, axilares y en regiones visibles del abdomen. Ateromatosis de vasos coronarios. Signos de daño hepático crónico.